Hallazgos:
AORTA TORACICA Grado de calcificación Válvula aortica: 4 Aorta ascendente: No se observan placas. Mediciones de raíz aortica Anillo valvular aórtico Diámetro máx. de anillo: 30.4 mm Diámetro min. de anillo: 20.1 mm Área de anillo: 4,76 cm2 Perímetro: 84 mm Raíz aortica y aorta ascendente Senos de Valsalva: 31 x 30 x 29 mm Diámetro min unión sino-tubular: 26 mm Diámetro máximo aorta ascendente: 32 x 30 mm Tronco coronario izq-anillo: 12 mm Coronaria derecha -anillo: 12 mm Arco aórtico: 23 mm. ANGULO MEJOR PROYECCION DE TRABAJO Oblicua anterior: 2 ° ; Caudal: 13 ° ILIACAS DERECHO IZQUIERDO Diam min Calcio Tortuosidad Diam min Calcio Tortuosidad Ostium iliaca común 5.8 Si Si 5.3 Si Si Iliaca común 7.2 Si Si 9.1 Si Si Iliaca externa 5.2 Si Si 6.2 Si Si Femoral común 5.0 Si Si 4.0 Si Si Subclavia derecha 5.0 Si 5.0 Si AORTA ABDOMINAL: Diam max: 20 x 80 mm (origen de tronco celiaco) Diam min: 14.5 x 12.5 mm (previo a la bifurcación) AAA: no Grado de calcio: moderado Estenosis arterias renales: no Otros hallazgos: Válvula aórtica tricuspide, presenta extensas calcificaciones a nivel de los velos y placa cálcica a nivel del anillo con protrusión de 5 mm hacia el tracto de salida del VI. Aorta de calibre conservado. Presenta algunas calcificaciones parietales en el arco aórtico, en la emergencia de sus ramas principales y en la porción descendente. No se observa calcificaciones de la aorta ascendente. Aurícula izquierda aumentada de tamaño, tiene un área aproximada de 38 mm2. Algunas calcificaciones en la arteria coronaria izquierda. Leve aumento de grosor de las paredes del VI. Calcificaciones del anillo mitral.

Impresión:
Cardiomegalia, con dilatación auricular izquierda y leve hipertrofia ventricular izquierda.